Informe de TC de tórax
Descripción de hallazgos: Vía aérea principal permeable. Engrosamiento bilateral de las paredes bronquiales, especialmente en los lóbulos inferiores. No se observan focos de condensación. Algunas densidades centrolobulillares periféricas y atelectasias subsegmentarias en el lóbulo inferior izquierdo. Banda atelectásica en língula. No se observa derrame pleural. Grandes vasos mediastínicos de calibre conservado. Corazón de tamaño normal. Calcificaciones en arterias coronarias. Linfonodos mediastínicos de tamaño normal. Catéter subclavio izquierdo con extremo en vena braquio cefálica izquierda. Fractura de aspecto antiguo del 6to arco costal izquierdo.
Impresión diagnóstica: Algunos signos inflamatorios bronquiales en el lóbulo inferior izquierdo. Ateromatosis cálcica de arterias coronarias.